TC de tórax

Hallazgos:
Enfisema pulmonar de predominio centrolobulillar, mayor en los lóbulos superiores. Cambios cicatriciales apicales bilaterales caracterizados por focos de ocupación del espacio aéreo, retráctiles, con calcificaciones en su espesor, asociado a disminución de volumen pulmonar y leve dilatación bronquial adyacente. Granuloma calcificado en el lóbulo superior izquierdo de 9 mm. Aumento de la atenuación en vidrio esmerilado y bandas parenquimatosas en el lóbulo inferior izquierdo, asociado a leve engrosamiento septal donde se observaba un foco de condensación en examen anterior. Leve derrame pleural derecho, sin evidencias de engrosamiento pleural, luego del uso de contraste endovenoso. Grandes vasos del mediastino de trayecto y calibre conservado. Ateroesclerosis aórtica. Corazón de tamaño normal. Leve derrame pericárdico. No se observan adenopatías hiliares o mediastínicas. Linfonodo retrocrural levemente aumentado de tamaño, mide 7 mm. No se observan lesiones óseas destructivas.

Impresión diagnóstica:
Focos fibrosos apicales bilaterales, con mayor probabilidad de secuelas de una tuberculosis. Enfisema pulmonar. Engrosamiento intersticial, bandas parenquimatosas y leve vidrio esmerilado en el lóbulo inferior izquierdo que impresiona en contexto de la resolución parcial de un foco de condensación reciente. Granuloma calcificado en el lóbulo superior izquierdo sin significado patológico. Leve derrame pleural derecho. Derrame pericárdico. Ateroesclerosis aórtica.